TOMOGRAFÍA COMPUTADA DE TÓRAX
HALLAZGOS: Árbol traqueo bronquial principal permeable. Cambios fibrosos en el pulmón derecho adyacente a la superficie pleural y de la pared sin cambios. Lesión osteolítica en arco póstero lateral de la séptima costilla derecha , asociada a área de condensación pulmonar con bronquioloectasias por tracción y bronquiectasias, la cual no presenta cambios significativos respecto a estudio previo. Fracturas desde la 5 hasta 9ª costilla derecha. Patrón reticular periférico presente en estudio previo, sin cambios. No se identifican otras áreas de condensación ni masas pulmonares. No se observa derrame pleural ni neumotórax. Aorta torácica, tronco de arteria pulmonar y troncos arteriales supra aórticos de calibre normal y permeables. Pequeñas calcificaciones a nivel del arco aórtico. Corazón de tamaño normal. No se observa derrame pericárdico. No se observan adenopatías mediastínicas. Nódulo retrocrural derecho de 15 mm y paravertebrales derechos de hasta 13 mm, no visible en el estudio previo.
IMPRESIÓN DIAGNÓSTICA: Lesión expansiva y lítica de la séptima costilla derecha, asociada a cambios fibrosos de origen actínico del parénquima pulmonar adyacente, de similares características que en estudio previo. Nódulos retrocrurales y paravertebrales derechas, no visibles en el estudio previo, que podrían corresponder a adenopatías. Signos de enfermedad pulmonar intersticial, patrón inconsistente con UIP, sin cambios al comparar con estudio previo. Fracturas costales derechas. Ateromatosis cálcica aórtica.